INFORME DE TC DE TÓRAX

DESCRIPCIÓN DE HALLAZGOS:
Tráquea y bronquios principales permeables. Arteria pulmonar, aorta y vasos supraaórticos de trayecto y calibre normales Corazón de tamaño normal No observo linfonodos mediastinicos aumentados de tamaño. Parénquima pulmonar de adecuada transparencia No se observan condensaciones No se observa derrame pleural ni neumotórax. En ventana ósea no se observa fracturas costales

IMPRESIÓN:
Examen sin hallazgos de lesión traumática